Informe de TC de tórax
Hallazgos: Tráquea y bronquios principales permeables. No se observan focos de condensación. No han aparecidos nódulos pulmonares de aspecto sospechoso. Superficies pleurales sin alteraciones. Corazón de tamaño normal. No se identifica derrame pericárdico. Grandes vasos mediastínicos permeables, de calibre conservado. No se observan linfonodos mediastínicos aumentados de tamaño. Reservorio de quimioterapia ubicado en la región pectoral superior derecha, con el extremo distal del catéter en la aurícula derecha. Pequeño foco esclerótico en el cuerpo vertebral de D 10, sin cambios. No se observan lesiones óseas de aspecto agresivo.
Impresión: Examen sin evidencias de diseminación torácica de primario conocido.